TC de tórax
Hallazgos: Tráquea y bronquios principales permeables. No se identifican imágenes de condensación. Gruesa banda atelectásica del lóbulo inferior izquierdo. y subsegmentarias del lóbulo inferior derecho. Pequeño nódulo pulmonar de 4 mm basal izquierdo (imagen 224). No se identifican otros nódulos pulmonares. Grandes vasos mediastínicos de calibre y trayecto conservados. No observo derrame pleural ni pericárdico. Corazón de tamaño normal. No se identifican adenopatías mediastínicas ni axilares. Algunos linfonodos periesofágicos de hasta 6 mm. Esqueleto torácico sin lesiones de aspecto agresivo evidentes.
Impresión diagnóstica: Pequeño nódulo pulmonar izquierdo, indeterminado.